TC de tórax
Hallazgos: Tubo traqueal bien posicionado. Tráquea y bronquios principales permeables. Pulmones poco insuflados. Imágenes de condensación periféricas, de aspecto atelectásico, con disminución de volumen de ambos lóbulos inferiores que comprometen principalmente los segmentos basales. No se identifican nódulos pulmonares de aspecto sospechoso. No se observa derrame pericárdico significativo. Derrame pleural laminar bilateral. Aorta torácica y vasos supraaórticos de calibre conservado, marcadamente elongados, con placas parietales calcificadas. Aumento de calibre del tronco de la arteria pulmonar, que mide 40 mm. También las ramas lobares se observan algo aumentadas de calibre. Las ramas distales presentan disminución abrupta de su calibre. Corazón aumentado de tamaño. Calcificaciones en el plano del anillo mitral, valvular aórtico y de las arterias coronarias. No se observa adenopatías mediastínicas, hiliares ni axilares. Tiroides heterogénea, con nódulos hipodensos bilaterales de hasta 13 mm a derecha. Esqueleto torácico sin lesiones infiltrativas. Secuelas de fracturas costales anteriores bilaterales. Acentuados cambios degenerativos en columna dorsal.
Impresión: Pequeños focos de condensación bibasales que pudieran ser de origen atelectásico. Considerar compromiso inflamatorio infeccioso según antecedentes clínicos. Cardiomegalia. Signos de hipertensión pulmonar. Ateromatosis aortocoronaria y de troncos supraaórticos. Bocio multinodular.